INFORME DE TC DE TÓRAX

ANTECEDENTES CLÍNICOS:
Cáncer gástrico. Se compara con tomografía de noviembre de 2018.

DESCRIPCIÓN DE HALLAZGOS:
Vía aérea principal permeable. No se observa focos de condensación. Persiste sin cambios un pequeño nódulo subsólido de 5 mm del segmento anterior del lóbulo superior derecho (imagen 100). Otros pequeños nódulos de hasta 3 mm apicales derechos, también sin cambios. No aprecio otros nódulos. Banda atelectásica basal izquierda. No se observa derrame pleural. Grandes vasos mediastínicos permeables y de calibre normal, con placas de ateroma hipodensas en aorta descendente. Corazón de tamaño normal, no se observa derrame pericárdico. Linfonodos mediastínicos de tamaño normal. Reservorio de quimioterapia en hemitórax anterior derecho, con extremo de catéter en vena cava superior. Secuelas de fracturas costales bilaterales. Signos de edema del tejido adiposo subcutáneo de la pared torácica.

IMPRESIÓN:
Pequeño nódulo en vidrio esmerilado del lóbulo superior derecho, sin cambios. Ateromatosis aórtica.